Tomografía computada de tórax

Descripción de hallazgos:
Árbol tráqueo-bronquial principal permeable. Grandes vasos mediastínicos de trayecto y calibre normal. Placas de ateroma calcificado en arco aórtico. Pulmones bien insuflados, sin imágenes de condensación ni nódulos. Quistes enfisematosos bilaterales de hasta 20 mm de diámetro. No se observa derrame pleural. No se observa linfonodos mediastínicos aumentados de tamaño. Corazón de tamaño normal. Esqueleto óseo sin lesiones de aspecto agresivo. Lesión adiposa en el espesor del músculo subescapular izquierdo. Colelitiasis.

Impresión:
Sin hallazgos sugerentes de diseminación secundaria. Enfisema pulmonar. Lesión de estirpe lipomatosa en el músculo subescapular izquierdo.